Tomografía computada de tórax
Hallazgos: Compromiso pulmonar difuso caracterizado por aumento de la atenuación del parénquima en vidrio esmerilado, Quistes de forma bizarra distribuidos al azar. Septos interlobulillares engrosados particularmente en las bases y algunas imágenes de condensación perilobulillar también en las bases. El árbol traqueobronquial principal se observa permeable. No se observan linfonodos mediastínicos aumentados de tamaño. Corazón de tamaño normal. No se observa derrame pleural.
Impresión diagnóstica: Los hallazgos descritos son compatibles con extensa neumonia por pneumocystis.